Tomografía computada de tórax
Hallazgos: En el parénquima se observa un tenue aumento de densidad, de predominio basal, en vidrio esmerilado, con algunas áreas de menor densidad que le da aspecto de mosaico. En el lóbulo inferior derecho se observa un quiste de 1.5 cm. y en el lóbulo inferior izquierdo dos quistes de 1.3 y 0.7 cm. Pequeños nódulos y opacidades nodulares pulmonares, menores de 4 mm., cuatro de ellas en el pulmón derecho y dos en el izquierdo. No se observan focos de condensación. Grandes vasos de configuración y calibre conservado. Ateromatosis aórtica. Corazón de tamaño normal. Linfonodos mediastínicos levemente prominentes, todos ellos de 10 mm. de diámetro menor.
Impresión: Las alteraciones visibles en el parénquima pulmonar (aumento de densidad en vidrio esmerilado) es inespecífico, pero sugiere cambios inflamatorios de la vía aérea distal. Pequeños quistes pulmonares. Nódulos pulmonares de aspecto tomográfico indeterminado.